TC de tórax
Hallazgos: Árbol tráqueo bronquial principal permeable. Pequeño nódulo calcificado de 2 mm de diámetro en el segmento superior del lóbulo inferior izquierdo. Fenómenos focales de atelectasia compresiva y fibrosis en el parénquima pulmonar adyacente a gruesos osteofitos de cuerpos vertebrales dorsales, particularmente a nivel del segmento superior del lóbulo inferior derecho. Cámaras cardíacas de tamaño dentro de rangos normales. Calcificaciones en arterias coronarias. No se observa derrame pericárdico. No se observa derrame pleural.
Impresión: Examen sin hallazgos sugerentes de diseminación intratorácica de su enfermedad de base.